Hallazgos: Árbol tráqueo-bronquial principal permeable. No se observan imágenes de condensación. Dos nódulos en el segmento anterior del lóbulo superior derecho de 3 mm (imágenes 52 y 68).. Superficies pleurales y pericárdica sin alteraciones. Grandes vasos mediastínicos de calibre y trayecto normal. No se observan linfonodos mediastínicos ni hiliares mayores a 10 mm. No se observan lesiones óseas destructivas.
Impresión diagnóstica: Pequeños nódulos de naturaleza indeterminada en el lóbulo superior derecho.